TOMOGRAFÍA COMPUTADA DE TÓRAX
ANTECEDENTES: Falla ventilatoria persistente post-operatorio.
HALLAZGOS: Se observan signos de una segmentectomía parcial apical derecha. Persiste la lesión cavitada que se observaba en estudios previos, sin embargo ha disminuido la condensación adyacente al comparar con estudio anterior. Se observa un tubo de drenaje pleural en la región apical derecha en relación a la zona quirúrgica y a la imagen cavitada descrita. Moderado derrame pleural derecho que se distribuye hacia posterior, con densidad aumentada (50 UH) compatible con hemotórax. Se observa un tubo de drenaje que ingresa por la región lateral y que se insinua en el derrame. Moderado derrame pleural izquierdo con atelectasia completa en el lóbulo inferior. Persiste leve enfisema pulmonar sin cambios. Aorta torácica de trayecto y calibre conservado. Aumento de calibre del tronco de la arteria pulmonar, mide 31 mm. Vía venosa con extremo en vena cava superior. Corazón de tamaño normal. No se observan adenopatías hiliares o mediastínicas. Leve derrame pericárdico. Estructura ósea sin lesiones destructivas o infiltrativas. Edema de la pared torácica. Leve enfisema de la pared torácica derecha. Líquido libre intraabdominal.
IMPRESIÓN: Cambios quirúrgicos apicales derechos. Persistencia de lesión cavitada en la región apical, con menor condensación adyacente al comparar con estudio previo. Hemotórax derecho moderado. Moderado derrame pleural izquierdo. Atelectasia completa del lóbulo inferior izquierdo, pasiva. Líquido libre intraabdominal.